TC de tórax
Hallazgos: Vía aérea principal permeable. No se identifica focos de condensación, ni nódulos pulmonares sospechosos. Patrón de retículo intralobulillar y un discreto gradiente apico-basal, asociado a bronquioloectasias por tracción. No se identifica áreas de panalización. No se observa derrame pleural. Pericardio sin alteraciones. Corazón de tamaño normal. Ateromatosis cálcica coronaria. Grandes vasos mediastínicos de trayecto y calibre normales. Calcificaciones parietales aórticas. No se observa adenopatías mediastínicas, hiliares ni axilares. Fractura antigua de clavícula izquierda. No se identifica otras lesiones traumáticas ni infiltrativas intratorácicas. Alambres de esternotomía continuos. Cambios post quirúrgicos de nefrectomía total izquierda.
Impresión: Signos de enfermedad pulmonar intersticial difusa fibrosante con patrón de posible UIP. Ateromatosis aortocoronaria.